Informe de TC de tórax

Descripción de hallazgos:
Vía aérea principal permeable. No se observa imágenes de condensación. Los nódulos pulmonares descritos en examen previo persisten sin variaciones significativas de tamaño. Se observa dos focos de densidades nodulares centrolobulillares en el segmento anterior del lóbulo superior derecho. No se observa derrame pleural ni neumotórax. Grandes vasos mediastinicos de trayecto y calibre conservados, con placas de ateroma parcialmente calcificadas parietales aórticas. Corazón levemente aumentado de tamaño, con crecimiento de las aurículas. Calcificaciones en arterias coronarias. Marcapasos en pared torácica anterior izquierda con electrodos con extremos en aurícula derecha y ventrículo derecho. No se observan linfonodos hiliares ni mediastínicos mayores de 10 mm. Reservorio de quimioterapia en pared torácica anterior derecha, con catéter con extremo insinuado en aurícula derecha. Pequeña hernia hiatal por deslizamiento.

Impresión diagnóstica:
Nódulos pulmonares bilaterales de naturaleza indeterminada estables en tamaño. Focos de densidades centrolobulillares que pueden traducir compromiso inflamatorio/infeccioso de la vía aérea pequeña. Cardiomegalia. Ateromatosis cálcica aórtica y de arterias coronarias. Pequeña hernia hiatal por deslizamiento.